TOMOGRAFÍA COMPUTADA DE TÓRAX
HALLAZGOS: Examen parcialmente limitado por adquisición en espiración. Adecuada opacificación de la arteria pulmonar hasta ramas segmentarias. No se observan defectos de llenado en el árbol arterial pulmonar compatibles con trombos. Tronco de la arteria pulmonar de 35 mm de diámetro. Corazón globalmente aumentado de tamaño, con dilatación de cavidades derechas. Pericardio fino. Restantes grandes vasos mediastínicos de calibre conservado. Ateromatosis aórtica y del territorio coronario izquierdo. Vidrio esmerilado parcheado bilateral, en patrón de empedrado, de predominio periférico en lóbulos superiores y medio, con distribución más difusa en ambos lóbulos inferiores, donde se asocia a focos de condensación en las porciones posteriores, mayor a derecha. El grado de compromiso pulmonar se estima en aproximadamente 60%. No se observa derrame pleural ni neumotórax. Árbol traqueo-bronquial principal permeable. Adenopatías subaórticas, paratraqueales anteriores y subcarinales de hasta 11 mm. Esqueleto torácico sin lesiones de aspecto agresivo.
IMPRESIÓN: Examen sin evidencia de tromboembolismo pulmonar. Neumonía bilateral con patrón altamente sugerente de COVID-19. Signos de hipertensión pulmonar. Ateromatosis aortocoronaria.